Hallazgos:
Artefacto por movimiento respiratorio y adquisición en espiración. Traquea con morfología en vaina de sable como se observa en casos de EPOC. Engrosamiento difuso de paredes bronquiales bilaterales. Pulmones hipoinsuflados. No se aprecia imágenes de condensación. Pequeños nódulos calcificados de 2 mm del segmento posterior del LSD y subpleural de 3 mm del segmento basal lateral de LII, benignos. Quiste pulmonar de 6 mm en el segmento basal lateral del LII. Enfisema centroacinar mayor en los lóbulos superiores. Leve patrón de atenuación en mosaico pulmonar bilateral, con algunas áreas hipodensas con menor número de estructuras vasculares en el segmento superior del lóbulo inferior izquierdo y língula, sugerentes de atrapamiento aéreo. Superficies pleurales y pericardio sin alteraciones. Corazón de tamaño normal. Imagen con densidad de tejido adiposo en íntima relación con la aurícula derecha. Placas ateromatosas calcificadas de los orígenes de arterias coronarias. Grandes vasos mediastínicos de trayecto y calibre normales. Placas ateromatosas cálcicas parietales aórticas. No se observa linfonodos mediastínicos aumentados de tamaño. Linfonodos cervical inferior izquierdo de 11 mm, inespecífico. Esqueleto torácico sin lesiones traumáticas ni infiltrativas evidentes.

Impresión diagnóstica:
Enfisema pulmonar. Signos de atrapamiento aéreo. Imagen nodular de aspecto adiposo que se proyecta en relación a la aurícula derecha. Podría corresponder a una lesión intracavitaria. Para mejor caracterización se sugiere considerar evaluar con angiotomografía (gatilllado) Ateromatosis aórtica y de arterias coronarias.